Hallazgos:
Árbol tráqueo-bronquial principal permeable. Grandes vasos mediastínicos de trayecto y calibre normal. Pulmones bien insuflados, sin imágenes de condensación. Bandas atalectásicas bibasales. Nódulo intracisural derecho de 4 mm e izquierdo de 7mm que parecen corresponder a linfonodos intrapulmonares. No se observa derrame pleural. No se observa linfonodos mediastínicos aumentados de tamaño. Corazón de tamaño normal.

Impresión:
Bandas atelectásicas bibasales. Nódulos intracisurales bilaterales que parecen corresponder a linfonodos.